HALLAZGOS:
Árbol traqueo bronquial permeable. Aorta permeable, de calibre normal, con placas de ateroma calcificadas a nivel del arco, también visibles en las arterias coronarias. Corazón de tamaño normal. Arteria pulmonar de calibre conservado, permeable. Vasos supraaórticos de configuración normal. Se identifican linfonodos aumentados de tamaño, mayores a 10 mms. en la región subcarinal, paratraqueal inferior y en hilio pulmonar derecho. Evaluación del parénquima pulmonar limitada por artefacto de movimiento, sin embargo en estas condiciones se identifican focos bilaterales múltiples de vidrio esmerilado, sin imágenes de cavitación ni de masas. Derrame pleural bilateral laminar.

IMPRESIÓN DIAGNÓSTICA:
Múltiples focos en vidrio esmerilado bilaterales, que pueden estar en el contexto de un proceso infeccioso en evolución. Adenopatías mediastínicas e hiliares derechas que pueden estar en el contexto de su patología de base. Derrame pleural bilateral laminar.